Descripción de hallazgos: Cánula de traqueostomía bien posicionada. Menor insuflación pulmonar. Algunos de los nódulos pulmonares se aprecian de menor tamaño que en estudio previo. Persisten de similar extensión las opacidades en vidrio esmerilado, sin embargo han aumentado los focos de relleno alveolar e imágenes condensación en la región peribronquial del lóbulo superior derecho. Engrosamiento liso de los septos. Leve aumento del derrame pleural derecho y similar derrame pleural izquierdo, ambos aún de leve cuantía, aunque determinan atelectasia lobar inferior izquierda y de los segmentos basales de lóbulo inferior derecho. Corazón sin cambios significativos. Dilatación de la arteria pulmonar, de hasta 39 mm. Adenopatías mediastínicas sin cambios. Catéteres venosos centrales derechos con extremos en vena cava superior. Resto del estudio sin cambios.
Impresión: Leve aumento aumento de las imágenes de condensación y relleno alveolar en relación al lóbulo superior derecho. Disminución de tamaño de algunos de los nódulos pulmonares. Signos de congestión e hipertensión pulmonar Derrame pleural bilateral que ha aumentado levemente a derecha y se asocia a atelectasias de ambas bases.